DESCRIPCIÓN DE HALLAZGOS:
Raíz aórtica de morfología tricúspide. El diámetro de la raíz aórtica alcanza 37 mm los senos, 24 mm en el plano anular y 29 mm en unión seno tubular. El arco aórtico de calibre normal, presentan origen convencional de troncos supraaórticos, ulcera en el arco distal, de una profundidad de 7 mm, no asociado a disección ni hematoma murales, y que no ha variado con respecto a estudios previos. Aorta torácica descendente tortuosa, de calibre normal. Arterias coronarias permeables en segmentos proximales, dominancia derecha. Troncos supraaórticos permeables. Corazón de tamaño normal. No hay alteración de la pleura, ni pericardio. Pulmones bien insuflados, sin opacidades patológicas.

IMPRESIÓN DIAGNÓSTICA:
Ulcera de arco aórtico distal, que no ha variado significativamente respecto a estudios previos.